TC de tórax

Descripción de hallazgos:
Las alteraciones congénitas en el contexto de una síndrome veno-lobar congénito ya descritas en estudios previos, sin cambios. Arbol tráqueo bronquial principal permeable. En el segmento ápico posterior del lóbulo superior izquierdo se observa una opacidad nodular en vidrio esmerilado, con finas espiculaciones que se irradian a la pleura, mide hasta 12 mm. Era visible en estudio previo con una opacidad aplanada, no evidente. Pequeño granuloma calcificado en el segmento anterior del mismo lóbulo. Grandes vasos mediastínicos de calibre y trayecto normal. El tronco de la arteria pulmonar mide 23 mm. , en la aorta descendente mide 33 mm. y en la aorta descendente mide 26 mm. Calcificaciones parietales en el arco aórtico. Corazón con dextroposición sin cambios respecto a examen previo. No se observa linfonodos mediastínicos aumentados se tamaño. No se observa derrame pleural ni pericárdico. Leve enfisema centro lobulillar. Ateromatosis calcificada del arco aórtico.

Impresión:
Opacidad nodular espiculada en el LSI que no era evidente en estudios previos, de etiología no precisada, que se sugiere controlar en 3 meses. Síndrome veno-lobar congénito. Enfisema pulmonar. Ateromatosis calcificada del arco aortico.